Tomografía computada de tórax
ANTECEDENTES: Descartar TEP y lesiones. Cáncer gástrico etapa IV. Derrame pleural masivo drenado. Se cuenta con tomografía computada de hace 4 días. HANLLAZGOS: Se logra buena opacificación de la arteria pulmonar y sus ramas principales, no identificando defectos de llene en el árbol arterial pulmonar compatibles con trombos. Tronco de la arteria pulmonar de 30 mm de diámetro. Cámaras cardiacas de tamaño conservado, con relación VD/VI < 1. Aumento del derrame pericárdico, actualmente moderado. Grandes vasos mediastínicos sin alteraciones. Adenopatías mediastínicas en espacios prevascular, paraaórticas e hiliares bilaterales de hasta 13 mm. También se identifican adenopatías en cadenas mamarias internas de hasta 8 mm e incontables adenopatías axilares y retropectorales izquierdas de hasta 16 mm. Algunos linfonodos paracardíacos derechos de hasta 6 mm. Tráquea y bronquios fuentes permeables, de calibre conservado. Engrosamiento liso de los septos interlobulillares asociado a áreas en vidrio esmerilado y engrosamiento de las paredes bronquiales. Disminución del derrame pleural bilateral, actualmente moderado a derecha asociado a neumotórax y leve a izquierda. Atelectasias segmentarias de ambos lóbulos inferiores. No se visualizan imágenes de condensación. Pequeños focos de relleno alveolar en el aspecto posterior de ambos campos pulmonares, mayores en bases y que pueden ser de origen congestivo. Leve enfisema de partes blandas en hemitórax derecho. Tubo de drenaje pleural con extremo distal en el aspecto posterolateral del tercio superior del hemitórax derecho. Drenaje pleural tipo pigtail en el aspecto posterior del tercio inferior del hemitórax izquierdo. Reservorio de quimioterapia en la región pectoral izquierda, con extremo distal del catéter en la vena cava superior. Sonda enteral con extremo distal infradiafragmático. Lesiones osteolíticas en cuerpos vertebrales con aspecto implantes secundarios, sin variación.
Impresión: Estudio sin evidencia de tromboembolismo pulmonar. Signos de edema pulmonar. Moderado hidroneumotórax derecho y leve derrame pleural izquierdo. Aumento del derrame pericárdico, actualmente de moderada cuantía. Múltiples adenopatías mediastínicas, en cadenas mamarias internas, axilares y retropectorales izquierdas, posiblemente secundarias. Lesiones óseas en esqueleto torácico de aspecto metastásico, sin cambios.